TC de tórax
Hallazgos: Tráquea y bronquios de calibre normal, permeables. Enfisema paraseptal sustancial y centrolobulillar confluente con algunas áreas de distorsión de la arquitectura del parénquima pulmonar de predominio en el lóbulo superior izquierdo. Grandes bulas enfisematosas, las de mayor tamaño en ambos lóbulos superiores, donde miden hasta 36 y 55 mm a derecha e izquierda respectivamente, sin variación significativa. Resolución de la opacidad nodular del lóbulo medio y del área de consolidación peribronquial del segmento basal medial del lóbulo inferior derecho, ambas de aspecto inflamatorio. También se observa resolución del compromiso en vidrio esmerilado del lóbulo medio, persistiendo solo discreto engrosamiento del intersticio. Persistencia de las áreas de aumento de densidad en vidrio esmerilado asociado a retículo subpleural y bronquiolectasias por tracción de los segmentos basales del lóbulo inferior derecho, sin variación significativa. Similares hallazgos se identifican en los segmentos basales del lóbulo inferior derecho aunque de significativa menor cuantía y sin variación significativa, existiendo. cierto respeto hacia las bases de ambos campos pulmonares. Nódulo sólido de 3mm de morfología poligonal en segmento apical del lóbulo superior derecho (imagen 62), sin cambios. No se han agregado nuevos nódulos pulmonares ni imágenes de condensación. Granulomas pulmonares bilaterales de hasta 2 mm. No se observa derrame pleural ni pericárdico. Corazón de tamaño normal. Calcificaciones en vasos coronarios. Tronco de la arteria pulmonar de calibre normal. Aorta torácica de calibre normal, elongada, con pequeñas placas de ateroma calcificadas en el cayado. Menor calibre y retracción de vena cava superior, sin cambios significativos. No se han observan linfonodos mediastínicos aumentados de tamaño. Esqueleto torácico sin lesiones de aspecto infiltrativo evidentes. Imagen esclerótica en el arco anterior de la sexta costilla derecha, de aspecto no agresivo, sin cambios. Nódulo suprarrenal de 15 mm izquierdo sin variación.
Impresión diagnóstica: Moderado a severo enfisema y compromiso intersticial pulmonar con incipientes áreas de fibrosis, posiblemente en contexto de enfermedad relacionada al tabaco, sin variación significativa. Resolución de los focos de condensación de aspecto inflamatorio del lóbulo inferior derecho y del lóbulo medio. Pequeño nódulo pulmonar derecho, estable. Leve ateromatosis aórtica. Ateromatosis de vasos coronarios. Nódulo suprarrenal izquierdo, sin cambios.